Tomografía computada de tórax

Hallazgos:
Se logra adecuada representación de tronco de arteria pulmonar y de sus ramas principales, las cuales son permeables, sin defectos de llene sugerentes de trombosis. El tronco de la arteria pulmonar es de calibre conservado, mide 29 mm de diámetro. La relación entre ventrículo derecho y ventrículo izquierdo es menor a 1. Corazón de tamaño conservado. Aorta torácica elongada, tortuosa, con calcificaciones parietales, de calibre conservado, mide 3,3 cm a nivel de la aorta ascendente y 2,5 cm a nivel de la descendente. Calcificación de coronaria izquierda y en válvula aortica. No se observa adenopatías mediastínicas. Árbol tráqueo-bronquial principal permeable. No se observa focos de condensación. Algunas bandas atelectásicas bibasales. No se observa derrame pleural, pericárdico ni neumotórax.

Impresión:
Sin evidencia de dilatación de aorta torácica, la cual es tortuosa con discreta ateromatosis. Examen negativo para tromboembolismo pulmonar. Calcificaciones coronarias.